TOMOGRAFÍA COMPUTADA DE TÓRAX
HALLAZGOS: Árbol traqueo bronquial principal permeable. No se observa imágenes de condensación ni nódulos sospechosos. Superficies pleurales y pericardio sin alteraciones. Corazón de tamaño normal. Grandes vasos de trayecto y calibre normales. Adenopatía mediastínica paraesofágica derecha de 12 mm. Linfonodos axilares bilaterales de hasta 13 mm. Esqueleto torácico sin lesiones traumáticas ni destructivas.
IMPRESIÓN: Adenopatía mediastínica paraesofágica y axilares bilaterales, inespecíficos.